Informe de TC de tórax

Hallazgos:
Árbol tráqueo-bronquial principal permeable. Grandes vasos mediastínicos de trayecto y calibre normal. Cateter venoso central yugular derecho con extremo distal en aurícula derecha. Pulmones poco insuflados, focos de condensación y atelectasia en ambos lóbulos inferiores. Derrame pleural leve bilateral. No se observa linfonodos mediastínicos aumentados de tamaño. Sonda enteral en esófago que se continua hacia el estómago. Corazón aumentado de tamaño. Imágenes nodulares hipodensas en ambos lóbulos tiroideos.

Impresión:
Focos de condensación bibasales asociados a derrame pleural leve. Nódulos tiroideos bilaterales.